TOMOGRAFÍA COMPUTADA DE TÓRAX

DESCRIPCIÓN DE HALLAZGOS:
Artefactos de movimiento que limitan la interpretación. En estas condiciones no se observan evidentes defectos de llene que sugieran trombos. Tronco de la arteria pulmonar de 23 mm de diámetro. Cámaras cardiacas de tamaño conservado, con relación VD/VI < 1. Ateromatosis aorto-coronaria y de vasos supraaórticos. Árbol traqueo-bronquial principal permeable. Trombosis de aspecto crónico del tercio medio y distal de la arteria subclavia derecha. Adenopatía calcificada de 12 mm paratraqueal inferior derecha. No se observan otros linfonodos mediastínicos aumentados de tamaño. La masa sólida en el mediastino posterior en posición infracarinal, descrita en el examen previo, ha aumentado de tamaño mide 10 x 62 mm en sus ejes transverso, anteroposterior respectivamente y presenta algunas burbujas aéreas en su interior. Ha aparecido extenso derrame pleural derecho, con signos de loculación, que compromete casi la totalidad del hemitorax ipsilateral, con colapso pulmonar casi completo y severa desviación del mediastino hacia el lado contralateral, determinando disminución de volumen y compresión del pulmón izquierdo, principalmente su lóbulo superior. Engrosamiento pleural derecho más evidente en la región medial y basal. Leve derrame pericárdico. Esqueleto torácico sin lesiones de aspecto agresivo.

IMPRESIÓN:
Examen sin evidencias de tromboembolismo pulmonar. Severo derrame pleural derecho, con signos de loculación. Atelectasia pulmonar derecha pasiva. Masa sólida de mediastino posterior de mayor tamaño respecto al examen previo. Leve derrame pericárdico. Resto del estudio sin variaciones.